Tomografía computada de tórax
Hallazgos: Examen técnicamente adecuado, con buena opacificación de la arteria pulmonar y sus ramas. No se observan defectos de llene en el árbol arterial pulmonar compatibles con trombos. Tronco de la arteria pulmonar de 24 mm de diámetro. Cámaras cardíacas de tamaño conservado, con relación VD/VI < 1. Grandes vasos mediastínicos sin alteraciones. Ateromatosis aórtica. No se observan linfonodos mediastínicos aumentados de tamaño. Superficies pleurales y pericardio sin alteraciones. Árbol traqueo-bronquial principal permeable. Disminución de los múltiples focos de condensación y áreas de vidrio esmerilado parcheadas de distribución central y periférica que comprometen todos los lóbulos pulmonares con mayor compromiso hacia los lóbulos inferiores. Esqueleto torácico sin lesiones de aspecto agresivo. Resto del estudio sin cambios
Impresión diagnóstica: Examen sin evidencias de tromboembolismo pulmonar. Control de neumonía COVID 19 con menor compromiso parenquimatoso respecto a estudio previo.